Informe de TC de tórax

Hallazgos:
Árbol tráqueo-bronquial principal permeable. No se observan imágenes de condensación o nódulos mayores de 5 mm. Superficies pleurales y pericardio sin alteraciones. No se observa derrame pleural. Corazón de tamaño normal. Grandes vasos mediastínicos de trayecto y calibre normales. No se observa linfonodos mediastínicos aumentados de tamaño. Esqueleto torácico sin lesiones.

Impresión diagnóstica:
Examen sin evidencia de neumonía.